Descripción de hallazgos: Árbol traqueo-bronquial principal permeable. Se observa moderado derrame pleural derecho, asociado a condensación-atelectasia de los segmentos basales y del segmento medial del lóbulo medio. Múltiples atelectasias subsegmentarias del lóbulo inferior izquierdo y otra atelectasia subsegmentaria lingular. Superficies pleurales y pericardio sin alteraciones. Nódulo pulmonar sólido de 3 mm en a lingula. Corazón de tamaño aumentado. Grandes vasos mediastínicos de trayecto y calibre normales. Ateromatosis calcica aortica. No se observan linfonodos mediastínicos aumentados de tamaño. Esqueleto torácico sin lesiones.
Impresión: Moderado derrame pleural derecho, asociado a condensación-atelectasia de los segmentos basales y del segmento medial del lóbulo medio. Múltiples atelectasias subsegmentarias basales izquierdas. Pequeño nódulo sólido lingular, de naturaleza indeterminada. Aumento del tamaño cardiaco. Ateromatosis calcica aortica.